Hallazgos: Árbol tráqueo-bronquial principal permeable. Grandes vasos mediastínicos de calibre normal. Arteria subclavia derecha aberrante como variante. Pulmones bien insuflados, sin imágenes de condensación ni nódulos. En particular en la región superior izquierda no se observan nódulos, masas pulmonares o engrosamiento pleurales. Escasas opacidades parenquimatosas periféricas inespecíficas en la língula. No se observa derrame pleural. No se observa linfonodos mediastínicos aumentados de tamaño. Corazón de tamaño normal. No se observan lesiones óseas.
Impresión: Escasas opacidades parenquimatosas en la língula inespecíficas que corresponden a lesiones residuales-atelectásicas o inflamatorias.